Tomografía computada de tórax

Descripción de hallazgos:
Árbol tráqueo-bronquial principal permeable. Pulmones bien insuflados, sin imágenes de condensación. No se observa derrame pleural ni neumotórax. Grandes vasos mediastínicos de trayecto y calibre normales. Adenopatías cervicales inferiores bilaterales hiperdensas de hasta 23 mm. Linfonodos mediastínicos de tamaño normal. Corazón de tamaño normal. Aumento de densidad del tejido adiposo del lecho tiroideo y de la región cervical anterior, posiblemente en contexto postquirúrgico.

Impresión:
Adenopatías cervicales inferiores bilaterales de aspecto metastásico.